INFORME DE TC DE TÓRAX
HALLAZGOS: Examen técnicamente adecuado, con buena opacificación de la arteria pulmonar y sus ramas. No se observan defectos de llene endovasculares en el árbol arterial pulmonar compatibles con trombos. Tronco de la arteria pulmonar de 25 mm de diámetro. Grandes vasos mediastínicos de calibre normal. Ateromatosis aórtica Linfonodos mediastínicos de tamaño normal. Cardiomegalia fundamentalmente a expensas de cámaras derechas. . Leve derrame pleural bilateral, mayor a izquierda. Árbol traqueo-bronquial principal permeable. Opacidades parcheadas en vidrio esmerilado en segmento anterior de LSD, segmento superior de LID, segmento lingular y segmentos basales de LII. Suturas de esternotomía continuas
IMPRESIÓN DIAGNÓSTICA: Examen negativo para tromboembolismo pulmonar. Opacidades pulmonares de caracteristicas inespecificas. Derrame pleural bilateral. Cardiomegalia .